TC DE TÓRAX

DESCRIPCIÓN DE HALLAZGOS:
Artefacto de movimiento respiratorio en las bases pulmonares, que disminuye la calidad de imagen. Adecuado contraste de la arteria pulmonar y sus ramas, no se identifica defectos de llenado que sugieran trombos. El tronco de la arteria pulmonar de calibre normal. Corazón de tamaño normal, no se observa derrame pericárdico. Aorta torácica de calibre normal, algunas calcificaciones parietales, así como en el origen de los troncos supraaórticos. No se observa derrame pleural ni adenopatías Vía aérea principal permeable. No se observa focos de condensación. Bandas atelectásicas basales derechas. Sin lesiones óseas de carácter agresivo.

IMPRESIÓN:
Sin evidencia tromboembolismo pulmonar.